Descripción de hallazgos: Examen con buena opacificación de la arteria pulmonar y sus ramas, limitado en su interpretación por artefacto de movimiento. Árbol traqueo-bronquial principal permeable. Pequeño traqueocele lateral derecho. Tubo traqueal a 40 mm de la carina. No se observan imágenes de condensación ni nódulos. Atelectasias bibasales. Superficies pleurales y pericardio sin alteraciones. No se observa neumotórax. No se identifican defectos de llene en el árbol arterial pulmonar compatibles con trombos. Tronco de la arteria pulmonar de 23 mm de diámetro. Cámaras cardiacas de tamaño conservado, con relación VD/VI < 1. Grandes vasos mediastínicos sin alteraciones. Como variante anatómica se observa el nacimiento de la arteria carótida izquierda del tronco braquiocefálico. No se observan linfonodos mediastínicos aumentados de tamaño. Burbujas aéreas en la región supraclavicular derecha, inespecíficas. Esqueleto torácico sin lesiones traumáticas ni infiltrativas evidentes. Tiroides de aspecto heterogéneo con nódulos pequeños hipodensos en su interior bilaterales.
Impresión diagnóstica: Examen sin evidenciarse de lesión traumática torácica reciente. Atelectasias bibasales. Nódulos tiroideos bilaterales, se sugiere estudio dirigido por ecografía cervical.